TC de tórax
Descripción de hallazgos: Árbol tráqueo-bronquial principal permeable. Grandes vasos mediastínicos de trayecto y calibre normal. Pulmones bien insuflados, sin imágenes de condensación. Numerosos nódulos con atenuación en vidrio esmerilado en ambos campos pulmonares, de distribución difusa, de 5 mm aproximadamente, al menos 20 a derecha, principalmente en lóbulo inferior. Al menos 7 en hemicampo izquierdo, en lóbulo inferior izquierdo. No se observa derrame pleural. No se observa linfonodos mediastínicos aumentados de tamaño. Corazón de tamaño normal. Osteofitos dorsales en pared anterior de vértebras. Nódulos tiroideos bilaterales.
Impresión diagnóstica: Control Cáncer de Colon con numerosos nódulos pulmonares bilaterales con atenuación en vidrio esmerilado, de aspecto indeterminado, de similares características a tomografía de septiembre 2013.